Tomografía computada de tórax

Hallazgos:
Se obtiene adecuado contraste del tronco pulmonar, el cual presenta un diámetro de 27 mm. No se observan defectos de llene a este nivel ni tampoco de sus ramas principales ni segmentarias. Corazón de adecuado tamaño, en especial la relación ventrículo derecho/ventrículo izquierdo es menor a 1. Calcificación del anillo valvular mitral. Adenopatías pre-vasculares y pre-traqueales, esta última alcanzando un diámetro axial de 11 mm. Arbol tráqueo bronquial permeable. Aorta de trayecto y calibre habitual con múltiples placas de ateroma cálcica. Foco atelectásico subpleural ubicado en el segmento posterior del lóbulo superior derecho, con algunas calcificaciones en su espesor. Nódulo ovalado espiculado, de 6 mm. ubicada en la língula. Como hallazgo incidental se observan imágenes hipodensas hepáticas sugerentes de quistes hepáticos.

Impresión:
Examen negativo para TEP. Atelectasia apical derecha de probable origen cicatricial. Nódulo pulmonar izquierdo carácter indeterminado. Adenopatías mediastínicas de carácter inespecífico. Placas de ateroma cálcica de la aorta torácica.